Tomografía computada de tórax
Descripción de hallazgos: Árbol traqueo-bronquial principal permeable. Múltiples focos de opacidades en vidrio esmerilado de distribución perihiliar y periférica, algunos de morfología redondeada, que comprometen todos los lóbulos pulmonares, de predominio en lóbulos inferiores. Superficie pleural y pericardio sin alteraciones. Corazón de tamaño normal. Grandes vasos mediastínicos de trayecto y calibre normal. No se identifican linfonodos mediastínicos mayores de 10 mm. No se observan lesiones óseas de aspecto agresivo. En los segmentos visibles del abdomen se observa disminución de densidad hepática,
Impresión: Neumonía multifocal con patrón sugerente COVID-19. Esteatosis hepática.